TC DE TÓRAX
HALLAZGOS: La imagen de condensación y atelectasia pulmonar derecha permanece sin cambios al comparar con estudio previo. El nódulo del lóbulo superior izquierdo a aumentado levemente de tamaño, actualmente mide 24 mm. Enfisema pulmonar centro lobulillar y paraseptal en ambos pulmones. Han disminuido significativamente las opacidades centro lobulillares en ambas bases pulmonares que se observaban en el estudio anterior. No se observa derrame pleural. Grandes vasos sin variaciones. Engrosamiento difuso y disminución de calibre de la carótida izquierda. Linfonodos hiliares y mediastínicos de tamaño normal. Corazón de tamaño normal. Leve cantidad de líquido pericárdico.
IMPRESIÓN: Leve aumento de tamaño del nódulo pulmonar del lóbulo superior izquierdo. Disminución significativa de las opacidades pulmonares basales visualizadas en estudio anterior. Condensación y cambios atelectásicos derechos sin variaciones.